Informe de TC de tórax

Hallazgos:
Vía aérea central permeable. Contenido hipodenso en bronquios basales distales del lóbulo inferior izquierdo, posiblemente impactacion mucosa. Dos nódulos pulmonares calcificados, en LID. Derrame pleural izquierdo de moderada cuantía con densidad líquida, de morfología biconvexa lo que sugiere loculación, si bien su valoración es limitada sin uso de contraste ev. Hay un derrame encapsulado independiente hacia anteromedial , paramediastinico. Atelectasia y condensación parcial lóbulo inferior izquierdo. Elevación del hemidiafragma izquierdo. Fenómenos atelectásicos del lóbulo superior izquierdo en segmento lingular. No se observa neumotórax. Corazón de tamaño normal. Aorta ascendente mide 38 mm., aorta descendente de 28 mm. y tronco arteria pulmonar de 27 mm.Ateromatosis en aorta descendente con calcificaciones marginales. Linfonodos mediastínicos subcarinales paratraqueales inferiores, paratraqueales superiores hiliares retrocrurales de hasta 13 mm. Adenopatías axilares izquierda de 15 mm. Esqueleto óseo sin lesiones destructivas. Parenquima hepático disminuido de atenuación en forma difusa.

Impresión:
Derrame pleural izquierdo encapsulado. Atelectasia y condensación parcial del lóbulo inferior izquierdo. Linfonodos mediastínicos hiliares y axilares izquierdos levemente aumentado de tamaño. Esteatosis hepática.